Tomografía computada de tórax
Hallazgos: Examen técnicamente adecuado, con buena opacificación de la arteria pulmonar y sus ramas. Extenso tromboembolismo pulmonar bilateral, excéntrico y que dilatada los vasos, que compromete la arteria pulmonar derecha e izquierda. A derecha se extiende a la arteria para lóbulo superior derecho con extensión segmentaria, hacia el lóbulo medio con compromiso del segmento medial y lateral, y para el lóbulo inferior con compromiso de los segmentos basales. A izquierda con extensión hacia los segmentos apicoposterior, anterior y lingulares del lóbulo superior izquierdo y a los segmentos basales izquierdos. Tronco de la arteria pulmonar de 33 mm de diámetro. Corazón de configuración habitual, con relación VD/VI mayor a 1, como leve dilatación del ventrículo derecho, asociado a reflujo de contraste hacia la vena cava inferior. Placas de ateroma calcificadas en arterias coronarias. Calcificaciones en plano valvular mitral. Placas de ateroma calcificadas en vasos supraaórticos y aorta. Adenopatía paratraqueal inferior derecha de hasta 13 mm. No se observa derrame pleural ni derrame pericárdico significativo. Árbol traqueo-bronquial principal permeable. No se observan focos de condensación. Bandas atelectásicas subsegmentarias bibasales. En el esqueleto torácico no se observan lesiones óseas destructivas. Cambios degenerativos dorsales.
Impresión diagnóstica: Extenso tromboembolismo pulmonar bilateral de aspecto agudo, con signos de sobrecarga ventricular. Dilatación del tronco de la arteria pulmonar, sugerente de hipertensión pulmonar. Placas de ateroma calcificadas en vasos supraaórticos, aorta y coronarias. Adenopatía mediastínica.